TC de tórax

Hallazgos:
Árbol traqueo bronquial principal permeable. No se observan imágenes de condensación. Pequeño nódulo sólido de 4 mm en el segmento posterior del LSD. Superficies pleurales y pericardio sin alteraciones. Corazón de tamaño normal. Grandes vasos mediastínicos de calibre y trayecto conservado. No se observan linfonodos aumentados de tamaño en el mediastino. No se observan lesiones destructivas en el esqueleto torácico. Esófago dilatado, de paredes delgadas, con contenido líquido y aéreo en su interior.

Impresión diagnóstica:
Pequeño nódulo del LSD, de carácter indeterminado. Dilatación esofágica.